TC de tórax

Descripción de hallazgos:
Aorta torácica y arteria pulmonar de calibre conservado. Placas cálcicas en aorta descendente y origen de la arteria subclavia izquierda. Arteria pulmonar de calibre conservado. Disminución de calibre de la vena yugular interna derecha distal. En el tronco braquiocefálico derecho se observa una fina imagen lineal que se extiende la vena cava superior compatible con un trombo. La vena cava superior en su región distal se observa disminuida de calibre en relación a un trombo parcialmente oclusivo a este nivel. Circulación colateral por la pared torácica y el mediastino. Corazón de tamaño normal. No se observa derrame pleural ni pericárdico. No se observan adenopatías hiliares ni mediastínicas. Tráquea y bronquios principales permeables. No se observan imágenes de condensación ni nódulos sospechosos mayores de 3 mm. Esqueleto torácico sin lesiones destructivas. Nódulo tiroideo izquierdo de 11 x 9 mm.

Impresión:
Trombosis venosa crónica del tronco venoso braquiocefálico derecho y de vena cava superior. Estenosis de la vena cava superior en la región distal. Circulación colateral por la pared torácica y el mediastino.